TC DE TÓRAX
HALLAZGOS: Examen técnicamente adecuado, con buena opacificación de la arteria pulmonar y sus ramas. No se observa defectos de lleno en árbol arterial compatibles con trombos. Tronco de la arteria pulmonar de 24 mm de diámetro. Cámaras cardíacas de tamaño conservado, con relación VD/VI menor a 1. Ateromatosis cálcica y no cálcica de vasos supraaórticos y aorta, con placa de aspecto ulcerado en el tercio inferior de la aorta descendente. Adenopatías paratraqueales inferiores bilaterales de hasta 11 mm, paratraqueal superior derecha y linfonodos prevasculares sin variación en tamaño. Sin derrame pleural ni pericárdico. Tráquea y bronquios fuentes permeables. Han aumentado las impactaciones mucosas los bronquios para el lóbulo inferior derecho. Masa pulmonar en el lóbulo superior derecho sin variaciones en sus características respecto al estudio previo. Tejido con densidad partes blandas hiliar derecho, desde la raíz del bronquio fuente hacia distal, que estenosa el bronquio y la arteria para el lóbulo superior derecho, la vena superior derecha, bronquio intermedio y bronquios segmentarios para el LID. Extenso enfisema paraseptal sustancial y centrolobulillar confluente de predominio superior. Engrosamiento septal adyacente a la lesión. Nódulos pulmonares bilaterales hasta 6 mm, de igual tamaño. Esqueleto óseo torácico sin lesiones de aspecto agresivo. Se ha retirado sonda enteral.
IMPRESIÓN DIAGNÓSTICA: Examen sin evidencia tromboembolismo pulmonar. El resto del estudio no presenta cambios significativos.